Hallazgos:
Árbol traqueo bronquial principal permeable. Pequeño traqueocele posterolateral derecho, no complicado. Pulmones sin imágenes de condensación ni nódulos mayores de 4mm. Fino retículo subpleural bilateral asociado a tenue vidrio esmerilado más evidente hacia el aspecto posterolateral de ambos campos pulmonares, siendo algo mayor en lóbulo superior derecho y en ambos lóbulos inferiores. En adquisición en prono disminuyen sólo levemente. Engrosamiento pleuropulmonar apical bilateral, inespecífico. No se aprecia derrame pleural ni pericárdico. Pericardio fino, sin alteraciones. Corazón de tamaño normal. Grandes vasos mediastínicos de trayecto y calibre normales. Mínima calcificación en arco aórtico. Linfonodos mediastínicos de tamaño normal. Esqueleto torácico sin lesiones agresivas.

Impresión:
Densidades retículares subpleurales que pudieran estar en contexto de enfermedad intersticial incipiente y sin elementos de fibrosis. Resto del estudio sin hallazgos patológicos significativos.